Tomografía computada de tórax
Descripción de hallazgos: Árbol tráqueo-bronquial principal permeable. Grandes vasos mediastínicos de trayecto y calibre normal. Pulmones bien insuflados, sin imágenes de condensación. Se observan nódulos en los siguientes segmentos: Anterior del LSD: 2 mm, sin cambios. Posterior del LSD: 5 mm (vidrio esmerilado), sin cambios. Basal lateral del LII , nódulo (vidrio esmerilado) de 3 mm , sin cambios Basal lateral del LII: 2 mm, sin cambios. Superior del LII: nódulo 15 mm de diámetro mayor con base pleural (antes de 14) m. No se observa derrame pleural ni pericardico. LInfonodo paratraqueal inferior derecho de 15 mm, sin cambios significativos. Corazón de tamaño normal. Esqueleto toracico sin alteraciones.
Impresión diagnóstica: Nódulos pulmonares sin cambios significativos